Informe de TC de tórax

Descripción de hallazgos:
Vía aérea principal permeable. Opacidades de vidrio esmerilado y escasos focos de relleno alveolar periféricos bilaterales, algunos de morfología redondeada, que comprometen todos los lóbulos pulmonares, con predominio en las regiones basales. No se observa derrame pleural ni neumotórax. Grandes vasos mediastínicos de calibre normal. Corazón de tamaño normal. No se observa derrame pericárdico. No se identifican adenopatías. No se aprecian lesiones óseas traumáticas ni de carácter agresivo. Esteatosis hepática.

Impresión:
Neumonía multifocal, con patrón altamente sugerente de COVID-19. Esteatosis hepática,